HALLAZGOS: Examen limitado por adquisición en espiración y movimiento respiratorio. Vía aérea principal permeable. Ha aparecido leve derrame pleural izquierdo y moderado a derecha. Atelectasia parcial del lóbulo medio y lóbulos inferiores. Grandes vasos mediastínicos permeables y de calibre conservado. Calcificaciones parietales aórticas y en troncos supraaórticos. Corazón de tamaño normal. Calcificaciones en el anillo mitral y arterias coronarias. No se observa derrame pericárdico. Linfonodos mediastínicos normales. Esófago dilatado, especialmente el segmento torácico proximal, con contenido líquido. Acentuados cambios degenerativos glenohumerales bilaterales. No se observa lesiones óseas de carácter agresivo.
IMPRESIÓN: Derrame pleural bilateral mayor a derecha. Atelectasias bilaterales. Ateromatosis aortocoronaria.